TOMOGRAFÍA COMPUTADA DE TÓRAX

HALLAZGOS:
Vía aérea principal permeable. No se observa focos de condensación ni nódulos pulmonares, tampoco derrame pleural. Grandes vasos mediastínicos permeables y de calibre normal. Dilatación de arterias bronquiales hasta 3 mm. Llama la atención menor calibre de algunas ramas de la arteria pulmonar en el lóbulo superior derecho segmento basal anteromedial del lóbulo inferior izquierdo, con menor densidad del contraste en este estudio no angiográfico. Corazón de tamaño normal, no se observa derrame pericárdico. Linfonodos mediastínicos normales. Leve aumento de tamaño de linfonodos hiliares derechos, sin variaciones. Reservorio subcutáneo pectoral derecho, con extremo de catéter en vena cava superior. Sin lesiones óseas de carácter agresivo.

IMPRESIÓN:
Sin evidencias de diseminación torácica. Dilatación de arterias bronquiales, que, asociado a los hallazgos descritos en el árbol arterial pulmonar, plantean el diagnóstico de tromboembolismo pulmonar crónico.